Tomografía computada de tórax

Hallazgos:
Arbol tráqueo bronquial principal permeable. En el parénquima pulmonar se visualiza escasas opacidades centro lobulillares en el segmento posterior del lóbulo superior derecho y segmento medial del lóbulo medio, sin conformar un foco de condensación propiamente tal. Banda parenquimatosa densa con retracción de parénquima adyacente, de aspecto cicatricial en segmento basal anterior de lóbulo inferior inquierdo. No observo derrame pleural. No observo lesiones cavitadas. En el mediastino uno se demuestra adenopatías. La aorta y la arteria pulmonar mantienen calibre normal. No hay alteraciones pericárdicas.

Impresión:
Muy escasas opacidades pulmonares, más probablemente en el contexto de bronquiolitis infecciosa.